Tomografía computada de tórax

Descripción de hallazgos:
Tráquea y bronquios principales permeables. No observo nódulos ni masas pulmonares, tampoco signos de consolidación ni compromiso intersticial. En mediastino no hay adenopatías. Corazón y grandes vasos de calibre y trayecto normal. Remanente tímico normal para la edad.

Impresión:
Sin hallazgos de significado patológico.